Tomografía computada de tórax

Hallazgos:
Vía aérea principal permeable. Se han resuelto casi completamente los focos de condensación peribroncovasculares de predominio superior descritos previamente, en su lugar persiste sólo tenue vidrio esmerilado y algunas bandas parenquimatosas. Enfisema paraseptal sustancial y centrolobulillar leve. El nódulo sólido del segmento superior del lóbulo inferior izquierdo ha disminuido de tamaño y densidad, mide 4 mm (previo 6 mm). Líquido pleural laminar bilateral. Grandes vasos mediastínicos permeables de calibre conservado. Calcificaciones parietales aórticas y en troncos supraaórticos. Corazón aumentado tamaño por dilatación de las cámaras derechas. Calcificaciones coronarias. No se observa derrame pericárdico. Hernia hiatal por deslizamiento, con líquido adyacente. Hernias diafragmáticas posteriores bilaterales con contenido adiposo, sin signos de complicación. Significativa disminución de tamaño de los linfonodos mediastínicos y axilares, actualmente de tamaño en rango normal. Catéter central izquierdo con extremo distal en vena cava superior. Esqueleto torácico sin lesiones destructivas. Pequeña costilla cervical bilateral .

Impresión:
Resolución de las condensaciones bilaterales y de las adenopatías axilares y mediastínicas. Enfisema pulmonar. Ateromatosis aortocoronaria. Dilatación de cámaras cardíacas derechas. Hernia hiatal.